DESCRIPCIÓN DE HALLAZGOS:
Árbol traqueo-bronquial principal permeable, de paredes engrosadas. Imágenes de reticulo intralobulillar asociado a bronquiectasias y bronquiolectasias por tracción, con panalización periférica de predominio en lóbulos superiores, sin gradiente apicobasal. No se observa focos de condensación ni nódulos sospechosos. Superficies pleurales y pericardio sin alteraciones. No se evidencia derrame pleural. Corazón de tamaño normal. Calcificaciones coronarias. Aorta de calibre normal. Tronco de la arteria pulmonar de diámetro aumentado, mide 32 mm. Adenopatías paratraqueales superiores e inferiores, subaórticas y subcarinales de hasta 21 mm de diámetro menor. Adenopatías hiliares bilaterales de hasta 21 mm.

IMPRESIÓN:
Enfermedad pulmonar difusa fibrosante, patrón inconsistente con UIP. Adenopatías mediastínicas e hiliares. Dilatación del tronco de la arteria pulmonar. Ateromatosis cálcica coronaria.